TOMOGRAFÍA COMPUTADA DE TÓRAX

HALLAZGOS:
Vía aérea central permeable. Extensas opacidades en vidrio esmerilado, de predominio periféricas y que comprometen todos los lóbulos pulmonares, algunas de ellas condensantes hacia las bases. No se observan nódulos sospechosos evidentes. Superficies pleurales y pericardio sin alteraciones. Corazón de tamaño normal. Grandes vasos mediastínicos de trayecto y calibre normal. El tronco de la arteria pulmonar mide 24 mm en este estudio no contrastado. No se observan linfonodos mediastínicos aumentados de tamaño. Espondilosis dorsal. Esqueleto torácico sin lesiones óseas traumáticas o de aspecto agresivo. Disminución difusa de la densidad hepática.

IMPRESIÓN:
Hallazgos altamente sugerentes de neumonía por COVID-19. Esteatosis hepática.